Informe de TC de tórax

Descripción de hallazgos:
Examen técnicamente limitado por artefacto de movimiento. No se observan defectos de llene en el árbol arterial pulmonar compatibles con trombos. Tronco de la arteria pulmonar de 22mm de diámetro. Cámaras cardiacas de tamaño conservado, con relación VD/VI > 1. Grandes vasos mediastínicos de calibre conservado. Ateromatosis aórtica. Se observa una adenopatía subaórtica de 14mm, con una calcificación. Pericardio sin alteraciones. Tráquea y bronquios principales permeable. Leve reticulación intralobulillar bilateral, mayor en las bases, asociado engrosamiento septal lingular y Bronquiectasias varicosas apicales y en segmento anterior del LSI, posiblemente por tracción. Atelectasias subsegmentarias en el LSI. No se observan nódulos mayores a 4mm. Leve derrame pleural izquierdo. Fracturas antiguas del tercer al noveno arco costal anterior izquierdo.

Impresión:
Examen sin evidencias de tromboembolismo pulmonar. Signos de enfermedad intersticial con elementos de fibrosis, asociado a bornquiectasias en LSI por tracción. Puede ser mejor caracterizado con TC de alta resolución. Leve derrame pleural izquierdo. Adenopatía mediastínica, inespecífica.. Ateromatosis aórtica.